TOMOGRAFÍA COMPUTADA DE TÓRAX
ANTECEDENTES CLÍNICOS: Fibrosis pulmonar. Obs NSIP.
HALLAZGOS: Tráquea y bronquios permeables, de calibre normal. Signos de enfermedad pulmonar intersticial caracterizado por aumento de atenuación en vidrio esmerilado, opacidades lineales e interfases irregulares, de distribución parcheada, con compromiso peribroncovascular y periférico. Escasas imágenes de panalización posteriores en lóbulos inferiores y algunas bronquiectasias por tracción. Irregularidad y leve dilatación bronquial en algunos bronquios segmentarios. Foco de ocupación del espacio aéreo aislado adyacente a la cisura mayor izquierda. No se observan nódulos sospechosos. Tenue patrón en mosaico, que se acentúa con los cortes en espiración. Superficies pleurales normales, sin derrame. Grandes vasos del mediastino de trayecto y calibre conservado. Placas de ateroma en la pared aórtica y en arteria subclavia izquierda. Placas de ateroma complejas en aorta descendente, con trombosis parietal. Corazón de tamaño normal. No se observan linfonodos hiliares o mediastínicos aumentados de tamaño. Aplastamiento de cuerpo vertebral de T8, sin desplazamiento de muro posterior. Densidad asimétrica de mama derecha. Linfonodo axilar derecho promimente.
IMPRESIÓN DIAGNÓSTICA: Signos de enfermedad pulmonar intersticial con elementos de fibrosis, sin patrón típico de UIP. En el diagnóstico diferencial se puede mencionar una neumonitis por hipersensibilidad crónica. Dada su distribución en parches una NSIP parece menos probable. Aterosclerosis aórtica con placa compleja en la aorta descendente. Aumento de densidad focal nodular en la mama derecha.